Tomografía computada de tórax
Hallazgos: Árbol traqueo bronquial principal permeable. Impactaciones mucosas en la vía aérea distal. Leve enfisema pulmonar paraseptal. Bronquiectasias y bronquiolectasias por tracción asociadas a opacidades reticulares y en vidrio esmerilado, en segmentos posteriores de ambos campos pulmonares, de distribución periférico y gradiente craneocaudal, heterogéneo, con mayor compromiso en bases pulmonares. No se observa panal. No se observa focos de condensación ni nódulos sospechosos. No se identifica derrame pleural. Corazón de tamaño normal. Grandes vasos mediastínicos son de trayecto habitual. El tronco de la arteria pulmonar mide 22 mm de diámetro. Pequeñas placas de ateroma en arco aórtico, aorta descendente y arterias coronarias. No se observa adenopatías. Linfonodos mediastínicos tenuemente calcificados. No se observan lesiones óseas traumáticas ni infiltrativas en esqueleto torácico. Marcadores metálicos en mama izquierda. Pequeña hernia hiatal por deslizamiento.
Impresión diagnóstica: Hallazgos descritos corresponden a enfermedad pulmonar difusa fibrosante, con patrón de probable UIP. Leve enfisema pulmonar. Ateromatosis aortocoronaria. Pequeña hernia hiatal.